Informe de TC de tórax
Hallazgos: Tráquea y bronquios principales permeables. No se observan imágenes de condensación ni nódulos pulmonares sospechosos. Opacidades de aspecto atelectásico en porciones dependientes de ambos lóbulos inferiores, posiblemente por fenómenos hipoventilatorios. Grandes vasos mediastínicos de calibre y trayecto normales. Superficies pleurales y pericardio sin alteraciones. No se observa neumotórax. Corazón de tamaño normal. No se identifican linfonodos mediastínicos aumentados de tamaño. Fracturas de los arcos costales anteriores de la 6º y 9ª derecha. Fractura impactada y con leve desplazamiento anterior del primer arco costal izquierdo, cercano a la articulación costoesternal. Aumento amplitud del espacio articular esternoclavicular, hallazgo que puede traducir subluxación.
Impresión: Fracturas de los arcos costales 6° y 9° derechos y del 1° arco costal izquierdo.